TC DE TÓRAX

DESCRIPCIÓN DE HALLAZGOS:
Tráquea y bronquios permeables, de calibre normal. Parénquima pulmonar sin focos de condensación ni nódulos sospechosos. Placas de calcio en la pared aórtica y en arterias coronarias. Las placas se distribuyen en la raíz aórtica, cayado y aorta descendente. Algunos clips quirúrgicos paraaórticos superiores. La aorta ascendente mide 44 mm, cayado aórtico 34 mm en la aorta descendente 29 mm. Arteria pulmonar de calibre conservado, mide 26 mm. Corazón aumentado de tamaño a expensas de las cavidades izquierdas. Prótesis valvular aórtica. El tronco braquiocefálico izquierdo se observa en contacto con el manubrio esternal, y de la pared libre del VD se relaciona con la región más baja del cuerpo esternal separado de este 4 mm. No se observan linfonodos mediastínicos aumentados de tamaño. Colelitiasis como hallazgo incidental. Suturas metálicas esternales.

IMPRESIÓN:
Aterosclerosis aórtica y coronaria. Prótesis valvular aórtica. Dilatación de la aorta ascendente.